Tomografía computada de tórax
Hallazgos: Vía aérea principal permeable de calibre normal. No se observa focos de condensación. Persiste muy tenue vidrio esmerilado difuso en el pulmón derecho, que no ha variado significativamente. No se identifica nódulos pulmonares. Tampoco derrame pleural. Grandes vasos mediastínicos de calibre normal. Corazón de tamaño normal, no se observa derrame pericárdico. Extensas calcificaciones en arterias coronarias, especialmente en la arteria DA. No se observa adenopatías. Sin lesiones óseas de carácter agresivo. Pequeña imagen focal hepática hipodensa en el domo de aspecto quístico.